Tomografía computada de tórax
Hallazgos: Examen limitado por artefacto de movimiento. Árbol traqueo bronquial principal permeable. Múltiples focos de opacidades en vidrio esmerilado, periféricos, en todo los lóbulos pulmonares, asociado a algunos focos de condensacion predominantemente en los lóbulos inferiores. No se identifican nódulos sospechosos. No se observa derrame pleural. Corazón de tamaño normal. Superficie pericárdica sin alteraciones. Grandes vasos mediastínicos de trayecto y calibre conservados. No se observan linfonodos mediastínicos ni axilares mayores de 10 mm. En el esqueleto torácico no se observan lesiones óseas destructivas.
Impresión: Neumopatía multifocal, con hallazgos altamente sospechosos de neumonía por COVID 19.